Informe de TC de tórax
Hallazgos: Fracturas en el aspecto postero lateral de los arcos costales de la 7ma, 8va y 9na costilla, con desplazamiento medial de estas. La 7ma y 8va costilla además presentan un tenue rasgo de fractura en el aspecto posterior, no desplazado. La 9na costilla muestra una fractura del arco posterior con desplazamiento hacia anterior. Fracturas en el aspecto postero lateral de los arcos costales de la 5ta, 6ta y 10ma costillas no desplazadas. Fractura conminuta del cuerpo de la escápula izquierda. Árbol traqueo-bronquial principal permeable. Condensación pulmonar basal izquierda, que en este contexto puede corresponder a una contusión pulmonar. Ésta asocia una pequeña imagen de burbuja aérea por el aspecto lateral y periférico que puede corresponder a una pequeña laceración, subyacente a una costilla fracturada. Atelectasia basal derecha. Neumotórax apical izquierdo. Enfisema centrolobulillar y paraseptal de predominio apical con bulas apicales derechas. Derrame pleural izquierdo leve de densidad líquida. No se observa derrame pericárdico. Moderada cantidad de enfisema subcutáneo en pared torácica y abdominal izquierda. Corazón de tamaño normal. Grandes vasos mediastínicos de trayecto y calibre normales. No se observan linfonodos mediastínicos aumentados de tamaño.
Impresión: Múltiples fracturas costales izquierdas, tres de ellas desplazadas y con 9na costilla flotante. Fractura conminuta del cuerpo de la escápula izquierda. Condensación basal izquierda que en este contexto puede corresponder a una contusión pulmonar asociado a probable pequeña laceración. Atelectasia basal derecha. Neumotórax apical izquierdo. Enfisema centrolobulillar y paraseptal. Derrame pleural izquierdo leve de densidad líquida. Moderada cantidad de enfisema subcutáneo.